TC de tórax
Hallazgos: Árbol traqueo-bronquial principal permeable. Engrosamiento bronquial. Enfisema pulmonar de predominio centrolobulillar. Opacidades micronodulares centrolobullillares mal definidas en segmento apical del lóbulo superior derecho, que pueden estar en relación con hábito tabáquico. Bandas atelectásicas en segmento anterior del LSD, lóbulo medio, segmento apicoposterior del LSI y segmentos basales de lóbulos inferiores. No se observan nódulos sospechosos. Superficies pleurales y pericardio sin alteraciones. Corazón de tamaño normal. Grandes vasos mediastínicos de trayecto y calibre normales. Ateromatosis aórtica, algunas de superficie irregular, y de arterias coronarias. Pequeño dilatación sacular en el aspecto lateral del arco aórtico. No se observan linfonodos mediastínicos aumentados de tamaño. Nódulo tiroídeo derecho de 9 mm. Esqueleto torácico sin lesiones traumáticas ni infiltrativas evidentes.
Impresión: Enfisema pulmonar. Ateromatosis aórtica y de arterias coronarias. Pequeña dilatación aneurismática del arco aórtico. Nódulo tiroídeo derecho.